Hallazgos:
Árbol traqueo-bronquial principal permeable. Pulmones sin imágenes de condensación ni nódulos sospechosos. Leve a moderado enfisema centrolobulillar y paraseptal en lóbulos superiores y algunos pequeños quistes aéreos. Superficies pleurales y pericardio sin alteraciones. Corazón de tamaño normal. Grandes vasos mediastínicos de trayecto y calibre normales. Placas calcificadas aórticas y vasos supraaórticos. En la rama arterial pulmonar para el segmento anterior del lóbulo superior izquierdo se observa fina imagen lineal hipodensa que impresiona corresponder a artefacto por flujo. No se observa linfonodos mediastínicos aumentados de tamaño. Esqueleto torácico sin lesiones traumáticas ni infiltrativas evidentes. Nódulo con densidad de tejido adiposo entre los músculos subescapulares izquierdos, con una fina cápsula.

Impresión:
Enfisema pulmonar. Ateromatosis aórtica y coronaria. Nódulo de estirpe lipomatosa subescapular izquierdo, posiblemente lipoma.